Tomografía computada de tórax

Hallazgos:
El ascenso del colon retroesternal se presenta de paredes bien definidas, salvo una pequeña area de su pared posterior en el tercio medio, menor que en estudio previo, en que la pared no realza. No hay colecciones en torno al asa ni gas extraluminal. Tráquea y bronquios permeables. Tubo de traqueostomía bien posicionado. Relleno alveolar en ambos lóbulos inferiores. Con reexpansión del lóbulo inferior derecho. Respecto al estudio previo han aparecido algunas opacidades en vidrio esmerilado centrolobulillar, y arbol en brote en el LSD. Disminución del neumotorax derecho, actualmente solo una minima lamina. Tubo de drenaje in situ. El derrame pleural izquierdo ha aumentado y el derecho a disminuido, presentando mínimo derrame laminar. Grandes vasos y corazón sin variaciones. Linfonodos mediastinicos no mayores a 1 cm.

Impresión:
Aumento del derrame pleural izquierdo. Condensaciones bibasales, probablemente atelectasicas. Tenue foco nuevo de bronquilitis en el LSD. Disminución del neumotórax derecho. Mejor definicion de la pared del asa ascendida.